HALLAZGOS: Árbol tráqueo-bronquial principal permeable. Grandes vasos mediastínicos de trayecto y calibre normal. Pulmones bien insuflados, sin imágenes de condensación ni nódulos sospechosos, con pequeñas bandas atelectásicas hacia los márgenes posteriores de ambos lóbulos inferiores, de predominio derecho. Pneumotorax derecho laminar. No se observa derrame pleural. No se observa linfonodos mediastínicos aumentados de tamaño. Corazón de tamaño normal. Rasgos de fractura transverso en el tercio proximal de 6°, 7° y 8° arcos costales derechos, sin desplazamiento ni conminución significativas.
IMPRESIÓN: Fracturas costales derechas. Pneumotorax laminar derecho.